Tomografía computada de tórax

Hallazgos:
Árbol traqueo-bronquial principal permeable. Pulmones adecuadamente insuflados, sin focos de condensación. Nódulos pulmonares sólidos, bilaterales, de distribución azarosa, distintos tamaños y predominio en las bases, los mayores en el segmento superior del lóbulo inferior derecho (imagen 160) de 15 mm y en el segmento basal medial del lóbulo inferior derecho de 12 mm (imagen 174). No se observa derrame pleural. Corazón de tamaño normal. Pericardio sin alteraciones. Calcificaciones coronarias. Stent en arteria coronaria DA. Reemplazo adiposo en la pared septoapical del VI, posiblemente secuela de infarto. Grandes vasos mediastínicos de trayecto y calibre normales. Discreta ateromatosis aórtica. No se observa linfonodos mediastínicos aumentados de tamaño. Esqueleto torácico sin lesiones destructivas. Leve acuñamiento de los cuerpos vertebrales T12 y L1.

Impresión:
Nódulos pulmonares bilaterales compatibles con metástasis. Ateromatosis aortocoronaria. Secuela de infarto del VI.